Informe de TC de tórax

Hallazgos:
Vía aérea principal permeable. No se observa focos de condensación ni nódulos pulmonares de morfología sospechosa. Pequeño nódulo pulmonar subpleural sólido de 4 mm en el segmento basal posterior del lóbulo inferior derecho. Nodulillos menores de 3 mm los lóbulos superiores, posiblemente impactación mucosa. Grandes vasos mediastínicos permeables y de calibre conservado. Placas de ateroma parcialmente calcificadas parietales aórticas. Corazón de tamaño normal, calcificaciones en arterias coronarias. No se observa derrame pericárdico, tampoco derrame pleural. Linfonodos de tamaño normal. Muy pequeños nódulos tiroideos hipodensos. Sin lesiones óseas de carácter agresivo.

Impresión diagnóstica:
Ateromatosis aortocoronaria.